Descripción de hallazgos:
Examen técnicamente adecuado, con buena opacificación de la arteria pulmonar y sus ramas. No se observan defectos de llene en el árbol arterial pulmonar compatibles con trombos. Tronco de la arteria pulmonar de 27 mm de diámetro. Cámaras cardiacas de tamaño conservado, con relación VD/VI < 1. Pericardio sin alteraciones. Grandes vasos mediastínicos sin alteraciones. Moderado derrame pleural derecho, con múltiples nódulos parietales en ambas pleuras. Adenopatías paratraqueales derechas de hasta 13 mm. Tráquea y bronquios principales permeables. Múltiples nódulos y masas sólidas difusas, de distribución aleatoria, de hasta 40 mm en el lóbulo inferior izquierdo. Lesión osteolítica del manubrio esternal, de aspecto agresivo. Masa ovalada ,de contornos lobulados y realce heterogéneo, de aspecto neoplásico mamaria izquierda de 68 x 55 mm.

Impresión:
Examen sin evidencias de tromboembolismo pulmonar. Lesión sólida ovalada mamaria izquierda, de aspecto neoplásico. Múltiples nódulos y masas pulmonares y lesión osteolítica del cuerpo esternal, ambos de aspecto secundario. Moderado derrame pleural derecho, con nódulos pleurales bilaterales, aspecto metastásico.. Adenopatías paratraqueales derechas, indeterminadas.